Tomografía computada de tórax

Hallazgos:
Vía aérea central permeable. Masa de bordes espiculados en el segmento anterior de lóbulo superior derecho y extensión al lóbulo medio, con una calcificación excéntrica puntiforme en su espesor, que contacta ampliamente y retrae una cisura accesoria completa del lóbulo superior y la pleura mediastínica, determina oclusión completa del bronquio y arteria para el segmento anterior del LSD y la arteria para el segmento medial del lóbulo medio. Mide aproximadamente 45 x 40 x 41 mm en los ejes transverso, anteroposterior y cefalocaudal respectivamente. Se asocia a pequeños nódulos satélite sólidos de 4 mm (imagen 100), cisurales de hasta 11 mm (imagen 149) y subpleurales de hasta 9 mm (imagen 251 en segmento basal posterior del lóbulo inferior derecho) en todos los lóbulos ipsilaterales, así como a adenopatías hiliares derechas de hasta 12 mm. No se observa nódulos sospechosos en el hemitórax izquierdo. Superficies pleurales sin alteraciones. Corazón de tamaño normal. No se observa derrame pericárdico. Grandes vasos mediastínicos de trayecto calibre normales. No se observa adenopatías mediastínicas ni axilares. Fracturas no desplazadas con signos de consolidación en evolución en el aspecto posterior y lateral del séptimo arco costal derecho, en relación a una lesión osteolítica de aspecto agresivo. Otra lesión osteolítica similar en el aspecto anterior del tercer arco costal izquierdo. Cambios degenerativos multisegmentarios de la columna cervical baja y dorsal.

Impresión diagnóstica:
Masa de aspecto neoplásico en los lóbulos superior derecho y medio con las características descritas, asociada a nódulos pulmonares y adenopatías hiliares ipsilaterales de aspecto secundario. Fracturas en hueso patológico costales bilaterales.